TC de tórax

Antecedentes clínicos:
Control de neumonía covid.

Descripción de hallazgos:
Vía aérea permeable y de calibre conservado. Tenue opacidades en vidrio esmerilado parcheadas bilaterales en mayor número en el lóbulo inferior derecho, posiblemente residuales. Banda parenquimatosa cicatricial basal derecha. No se observa derrame pleural. Aorta y arteria pulmonar de calibre conservado. Corazón de tamaño normal. Linfonodos hiliares y mediastínicos de tamaño normal. Esófago de grosor conservado. Estructura ósea sin lesiones destructivas o infiltrativas. Fractura de clavícula izquierda antigua.

Impresión:
Tenues opacidades en vidrio esmerilado bilaterales, con mayor probabilidad residuales.